Descripción de hallazgos:
Vía aérea principal permeable. No se observa focos de condensación ni nódulos pulmonares sospechosos. Nódulo poligonal subpleural en el lóbulo inferior derecho, con aspecto de linfonodo intrapulmonar. Nódulo sólido de 5 mm en el segmento basal lateral del lóbulo inferior izquierdo (imagen 119) y nódulo de 3 mm en el segmento basal anteromedial del mismo lóbulo (imagen 117). Otro pequeño nódulo subpleural de 3 mm en segmento anterior de lóbulo superior izquierdo (imagen 77). Imágenes aisladas de enfisema pulmonar paraseptal. Grandes vasos mediastínicos de calibre conservado. Algunas calcificaciones parietales en el arco aórtico, no se observa calcificaciones de la raíz aórtica ni de la aorta ascendente. Corazón de tamaño normal. Calcificaciones extensas en arterias coronarias. No se observa derrame pericárdico. Pequeña hernia hiatal por deslizamiento. No se identifica adenopatías. Esqueleto torácico sin lesiones traumáticas o infiltrativas.

Impresión diagnóstica:
Ateromatosis aortocoronaria. Pequeños nódulos pulmonares izquierdos de naturaleza indeterminada. Hernia hiatal.